TC DE TÓRAX
HALLAZGOS: Árbol traqueo-bronquial principal permeable. No se observan imágenes sugerentes de condensación. Densidades lineales de aspecto residual en ambos lóbulos superiores e inferiores. No se observan nódulos sospechosos. Superficies pleurales y pericardio sin alteraciones. Corazón de tamaño normal. Grandes vasos mediastínicos de trayecto y calibre normales. El tronco pulmonar mide 25 mm. Ateromatosis parietal de la aorta. Calcificaciones en el plano valvular aortico. Calcificaciones en arterias coronarias. No se observan linfonodos mediastínicos aumentados de tamaño. Persiste pequeña exostosis del arco posterior de la sexta costilla izquierda, sin cambios.
IMPRESIÓN DIAGNÓSTICA: Ateromatosis aortocoranaria. Esclerosis calcificada de la valvula aórtica.